Tomografía computada de tórax
Hallazgos: Tronco de arteria pulmonar, sus ramas lobares y segmentarias de calibre conservado y permeables, sin imágenes endoluminales sugerentes de trombo, Aorta de calibre conservado. Presenta una imagen hipodensa lineal, distal a la emergencia de la arteria subclavia izquierda, sin extensión hacia distal Estenosis significativa de la vena subclavia izquierda a nivel del cruce con el primer arco costal, asociado a circulación colateral recobrando su lumen en la confluencia con la vena yugular. Cavidades cardiacas de amplitud conservada. En los cortes abdominales altos se observa adecuada emergencia del tronco celiaco, con su rama hepática y esplénica, arteria mesenterica superior y ambas arterias renales, de calibre conservado y permeables. Resto del examen sin cambios respecto a TC de tórax contemporánea
Impresión diagnóstica: Imagen sugerente de flap de disección aortico distal a la emergencia de la arteria subclavia izquierda, sin extension hacia distal. Estenosis significativa de la vena subclavia izquierda, asociado a circulacion colateral dorsal.